TC de tórax
Hallazgos: Defecto de llene compatible con trombo en la rama segmentaria para el segmento basal posterior izquierdo. Calibre del tronco de la arteria pulmonar alcanza 2,2 cm.La relación entre el diámetro del ventrículo derecho y el ventrículo izquierdo es menor a 1.No se observa derrame pericárdico ni derrame pleural.Pequeñas opacidades lineales pulmonares basal pulmonar derecha, inespecífica. El calibre de las arterias bronquiales se encuentra dentro de lo normal.
Impresión diagnóstica: Pequeñas opacidades pulmonares basales derechas, inespecíficas.